TC de tórax

Hallazgos:
Tráquea y bronquios principales permeables, de calibre normal. Opacidades reticulares subpleurales bilateral con discreto predominio basal, asociado tenue vidrio esmerilado y algunas bronquiolectasias en segmentos basales posteriores de ambos lóbulos inferiores, mayor a izquierda. Nódulo sólido subpleural de 5 mm en segmento basal posterior del lóbulo inferior izquierdo (imagen 218). No se identifican imágenes de condensación. Imagen quística aérea de pared fina de 17 mm a nivel perihiliar derecho. No se observa derrame pleural. Mínima cantidad de líquido pericárdico. No se identifican linfonodos mediastínicos mayores de 10 mm. Corazón de tamaño normal. Grandes vasos mediastínicos de trayecto y calibre normal. Escasas placas ateromatosas aórticas en región sinusal. Cambios degenerativos en columna vertebral. Esqueleto torácico sin lesiones infiltrativas. Esófago dilatado, con contenido hidroaéreo.

Impresión:
Hallazgos sugerentes de enfermedad pulmonar intersticial incipiente, considerar causa secundaria. ¿Colagenopatía?. Nódulo en segmento basal posterior del LII, indeterminado. Mínimo derrame pericárdico. Dilatación esofágica.